Informe de TC de tórax

Hallazgos:
Opacidades pleuropulmonares periféricas, con bronquiectasias por tracción en ambos lóbulos superiores y segmentos superiores de los lóbulos inferiores. Se asocia a disminución de volumen y distorsión de la arquitectura pulmonar. Se asocia a signos de enfermedad la vía aérea caracterizada por bronquiectasias, impactación mucosa de bronquios subsegmentarios y numerosas opacidades centrolobulillares con morfología en árbol en brote. En los lóbulos inferiores se observa algunos focos pulmonares periféricos de base pleural, sin signos de fibrosis. Vía aérea principal permeable. No se observa linfonodos mediastínicos aumentados de tamaño.

Impresión:
Los hallazgos descritos en los lóbulos superiores son sugerentes de una fibroelastosis pleuropulmonar. Signos de enfermedad de la vía aérea y focos de condensación en las bases, compatibles con cuadro infeccioso multifocal.